Tomografía computada de tórax

Hallazgos:
Árbol traqueo-bronquial principal permeable. Pulmones adecuadamente insuflados, sin imágenes de condensación ni nódulos sospechosos. Superficies pleurales y pericardio sin alteraciones. Corazón de tamaño normal. Calcificaciones coronarias y del plano valvular aórtico, lo que da un score de calcio de 2092 UA. Grandes vasos mediastínicos de trayecto y calibre normales. Algunas placas ateromatosas calcificadas en arco aórtico. No se observa calcificaciones de la aorta ascendente. No se observan linfonodos mediastínicos aumentados de tamaño. Esqueleto torácico sin evidencia de lesiones traumáticas ni destructivas. Disminución de densidad del parénquima hepático.

Impresión diagnóstica:
Ateromatosis aortocoronaria. Signos de valvulopatía aórtica. Esteatosis hepática difusa.